Informe de TC de tórax

Hallazgos:
Examen que presenta artefactos de movimiento que degradan la calidad de la imagen. Se logra una regular opacificación de la arteria pulmonar y sus ramas principales. No se identifican defectos de llene en el árbol arterial pulmonar compatibles con trombos en estas condiciones. Tronco de la arteria pulmonar de 30 mm de diámetro. Cámaras cardiacas de tamaño conservado, con relación VD/VI < 1. Grandes vasos mediastínicos sin alteraciones. No se identifican adenopatías mediastínicas No se observa derrame pleural ni pericárdico. Árbol traqueo-bronquial principal permeable. No se identifican focos de condensación ni nódulos pulmonares sospechosos. Bandas atelectásicas en ambos lóbulos inferiores Esqueleto óseo torácico sin lesiones destructivas. Algunos cambios degenerativos en los discos intervertebrales dorsales bajos

Impresión:
Examen sin evidencias de tromboembolismo pulmonar. Leve dilatación del tronco de la arteria pulmonar.